TC DE TÓRAX
HALLAZGOS: Árbol traqueo-bronquial principal permeable. Pulmones sin imágenes de condensación ni nódulos mayores de 5 mm. Superficies pleurales y pericardio sin alteraciones. Corazón de tamaño normal. Grandes vasos mediastínicos de calibre y trayecto normales. Aumento del diámetro de la vena ácigos y hemiácigos, sin defectos de llene en su interior. Vena cava superior permeable, auricular derecha de calibre normal, permeable. Extenso edema difuso de la parte baja de la pared torácica, con líquido laminar, asociado a una extensa red de colaterales venosas superficiales por la pared torácica, principalmente hacia venas subclavias. No se observan linfonodos mediastínicos mayores de 10 mm. Espondilosis dorsal y nódulos de Schmörl. Esqueleto torácico sin lesiones traumáticas ni infiltrativas.
IMPRESIÓN: Dilatación de las venas ácigos y hemiácigos, colaterales venosas superficiales y extenso edema generalizado, en el contexto de trombosis conocida de la vena cava inferior.